Hallazgos: Examen limitado por artefactos de movimiento durante la adquisición. Se logra adecuado contraste a nivel de arteria pulmonar y ramas segmentarias. No se observan defectos de llene sugerentes de trombos. Arteria pulmonar a nivel de la bifurcación de calibre normal, mide 28 mm. Aorta permeable y de calibre normal, sin imágenes espontáneamente hiperdensas ni flap de disección. Cámaras cardiacas de tamaño normal, sin desviación de septo y con relación VD/VI menor a 1. Placas de ateroma en aorta y coronarias. Árbol tráqueo-bronquial principal permeable. Bronquiectasias quísticas, cilíndricas y varicosas en segmento apical y anterior del LSD y, en menor medida, en segmento medial del lóbulo medio y língula. Signos de disminución de volumen del lóbulo superior derecho. Foco de relleno alveolar ovalado, con centro hipodenso en segmento apical del LSD, adyacente a las bronquiectasias. Pequeños focos de engrosamiento pleural apicales bilaterales de aspecto residual. Nódulo de 4 mm en el segmento apical de LSD. Opacidad alargada lingular de 7 mm. Tenues opacidades pulmonares reticulares bilaterales periféricas, asociadas a escasas bronquiolectasias. No se observa panalización. No se observa derrame pleural. No se observan linfonodos mediastínicos aumentados de tamaño. Linfonodos hiliares derechos de 7 mm. Dilatación leve de la vía biliar intrahepática central y de la extrahepática hasta 13 mm, afinándose hacia distal. Pequeñas fracturas costales izquierdas de aspecto antiguo.
Impresión: Bronquiectasias en lóbulo superior derecho, lóbulo medio y língula. Foco de relleno alveolar en lóbulo superior derecho. Linfonodos hiliares derechos levemente aumentados de tamaño. Signos de enfermedad pulmonar difusa con escasos elementos de fibrosis. Pequeño nódulo pulmonar derecho de naturaleza indeterminada. Ateromatosis aórtica y coronarias. Dilatación de la vía biliar intra y extrahepática.